INFORME DE TC DE TÓRAX
HALLAZGOS: Árbol traqueo-bronquial principal permeable. Condensaciones en segmentos basales de ambos lóbulos inferiores. Leve derrame pleural y neumotórax izquierdo. Corazón de tamaño normal. Pericardio sin alteraciones. Grandes vasos mediastínicos de trayecto y calibre normales. Placas ateromatosas aórticas. Ubicada en el espacio prevascular se observa una masa de bordes lobulados, homogénea, con densidad de 13 UH en fase sin contraste, que mide 35 x 21 x 30 mm. Se visualizan adenopatías de hasta 13 mm paratraqueales inferiores derecha e izquierda, supraclaviculares y mamaria interna izquierda de hasta 7 mm. Fractura del arco anterior de las costillas cuarta , quinta, sexta y séptima izquierdas, con leve desplazamiento de la 6ta costilla.
IMPRESIÓN: Leve hidroneumotórax izquierdo asociada a condensaciones en segmentos basales de ambos campos pulmonares. Fracturas costales izquierdas. Masa mediastínica anterior que se sugiere estudiar con TC tórax con contraste. Adenopatías mediastínicas, supraclaviculares y mamaria izquierda. Ateromatosis aórtica.